TC de tórax

Descripción de hallazgos:
Árbol traqueo-bronquial principal permeable. Pulmones adecuadamente insuflados, sin imágenes de condensación. Nódulos pulmonares en lóbulo inferior derecho (6 mm, imagen 205) y lóbulo inferior izquierdo (5 mm, imagen 248). Tenues áreas con opacidad en vidrio esmerilado paravertebral derecha y posteriores bilaterales. Estas últimas podrían corresponder a hipoventilación. No se observa derrame pleural ni neumotórax Superficies pleurales y pericardio sin alteraciones. Corazón de tamaño normal. Calcificación de los velos aórticos, Grandes vasos mediastínicos de trayecto y calibre normales. Placas ateromatosas calcificadas coronarias y aórticas. No se observan linfonodos mediastínicos aumentados de tamaño. Esqueleto torácico sin lesiones destructivas ni traumáticas Pequeña hernia hiatal por deslizamiento. Clips metálicos en lecho vesicular.

Impresión:
Pequeños nódulos pulmonares de naturaleza indeterminada. Valvulopatía aórtica. Ateromatosis coronaria y aórtica. Pequeña hernia hiatal.